Tomografía computada de tórax
Hallazgos: Tráquea y bronquios principales permeables. Parénquima pulmonar parcialmente insuflado, presenta escasas opacidades tenues en vidrio esmerilado en ambos lóbulos inferiores, de aspecto inflamatorio infeccioso. Nódulo de 4 mm en el lóbulo superior izquierdo (imagen 101). Superficies pleurales sin alteraciones. Respecto a tomografía del 8 de junio se ha resuelto el derrame pericárdico. La aorta torácica de calibre normal. Persiste la dilatación del tronco de arteria pulmonar, que alcanza 32 mm. No hay evidencia tromboembolismo pulmonar central. Numerosos linfonodos paratraqueales, que no supera los 10 milímetros. No se demostró lesiones óseas destructivas. Incidentalmente se observa aumento de tamaño de la glándula tiroides, la que tiene aspecto nodular.
Impresión: Signos de hipertensión pulmonar. Pequeños focos en vidrio esmerilado de predominio en lóbulos inferiores, de aspecto inflamatorio - Infeccioso. Pequeño nódulo pulmonar indeterminado. Resolución del derrame pericárdico previamente visible. Bocio nodular.